Antecedentes clínicos: TVP en estudio.
Hallazgos: Tráquea y bronquios principales de calibre normal, permeables. No se identifica lesiones nodulares pulmonares de aspecto sospechoso ni áreas de condensación. Cavidades pleurales libres. Corazón de tamaño y configuración normales. Arteria pulmonar de calibre normal, no se observa trombos en sus ramas principales. Aorta de calibre normal. No se observa adenopatías mediastínicas ni axilares. No se identifica lesiones óseas.
Impresión: Examen sin hallazgos patológicos.